Hallazgos: Árbol tráqueo - bronquial principal permeable. Engrosamiento de las paredes bronquiales y bronquiolares y dilatación principalmente en lóbulo inferior izquierdo y lóbulo medio, asociada a tapones mucosos, pequeños focos de relleno alveolar periféricos y opacidades centrolobulillares, algunas en “árbol en brote”. Extenso foco de condensación del lóbulo inferior derecho, con densidad heterogénea, sin áreas líquidas. También hay un pequeño foco de relleno alveolar en la periferia del segmento lingular inferior. Leve a moderado derrame pleural derecho, parcialmente loculado, con un tenue realce pleural en su aspecto basal posteromedial. Derrame pleural laminar izquierdo. Corazón de tamaño normal. Mínimo derrame pericárdico. Conglomerado de adenopatías subcarinal que mide aproximadamente 15 mm en el eje menor. Pequeños linfonodos paratraqueales e hiliares derechos, de hasta 7 mm. Esqueleto torácico sin evidencia de lesión traumática ni infiltrativa. En el segmento hepático VIII se identifica una lesión hipodensa, de aproximadamente 28 mm, de márgenes irregulares, que contacta la periferia del órgano. Bazo aumentado de tamaño, mide 13,4 cm de longitud.
Impresión: Extenso foco de condensación del lóbulo inferior derecho y otros pequeños focos de relleno alveolar del lóbulo medio y lóbulo inferior izquierdo, de aspecto inflamatorio - infeccioso. Moderado derrame pleural loculado y con algunos signos de exudado. Bronquiectasias bilaterales. Adenopatías subcarinales. Lesión focal hepática, de naturaleza indeterminada. Esplenomegalia leve.